TOMOGRAFÍA COMPUTADA DE TÓRAX

Antecedentes clínicos: Covid-19. Obs COP. Se cuenta con AngioTC del 08/04/2020. Hallazgos Examen con importante artefacto de movimiento, mayor a hacia las bases pulmonares, en estas condiciones: Árbol traqueo-bronquial principal permeable, con algunas secreciones traqueales. Los focos de condensación periféricos con broncograma aéreo han disminuido significativamente o se han resuelto, y algunos focos de vidrio esmerilado se han vuelto más densos, particularmente a izquierda. Actualmente se observan opacidades periféricas en vidrio esmerilado y relleno alveolar parcheados, junto a opacidades lineales en la mayoría de los lóbulos pulmonares sin un patrón específico. No observo nódulos de aspecto sospechoso. Superficies pleurales y pericardio sin alteraciones. Corazón de tamaño normal. Ateromatosis coronaria. Grandes vasos mediastínicos de calibre conservado. Persiste un defecto de llene en ramas para el segmento apical del lóbulo superior derecho. Algunas placas calcificadas en aorta descendente. Se mantienen las adenopatías cervicales inferiores izquierdos, paratraqueales superiores derechos, subaórticos, subcarinales e hiliares bilaterales de hasta 12 mm. Esqueleto torácico sin lesiones de aspecto agresivo. Sonda enteral avanzada hacia abdomen.

IMPRESIÓN:
Disminución de los focos de condensación pulmonar y aumento de densidad de focos de vidrio esmerilado bilaterales. Resto del estudio sin cambios significativos.